Hallazgos: Vasos mediastínicos de calibre normal. Corazón de tamaño normal. No se observan adenopatías mediastínicas mayores de 10 mm. Tráquea y bronquios principales permeables. Se observan numerosas lesiones cavitadas en ambos campos pulmonares, la de mayor tamaño en el segmento posterior del lóbulo superior derecho mide aproximadamente 3.6 cm de diámetro mayor y contacta la pared torácica, aparentemente sin invadirla. Las paredes de estas lesiones son de grosor variable. En algunos segmentos se observa conglomerados de densidades centrolobulillares en “arbol en brote”. No se observa derrame pleural ni neumotórax.
Impresión: Múltiples lesiones nodulares cavitadas en ambos campos pulmonares, probablemente de origen neoplásico, en consideración a los antecedentes de masas retroperitoneales y masa pelviana. No es posible descartar la posibilidad de lesiones infecciosas, particularmente por la reciente aparición de éstas.